Tomografía computada de tórax

Hallazgos:
Tráquea y bronquios permeables. Enfisema pulmonar centro lobulillar y paraseptal sin variaciones. Pequeño granuloma calcificado en el pulmón derecho. No se observan nódulos sospechosos. Placas pleurales descritas en exámenes previos sin cambios. Corazón y grandes vasos sin cambios. No se observan adenopatías hiliares o mediastínicas.

Impresión:
Enfisema pulmonar. Nódulo calcificado de aspecto benigno. Placas pleurales sin cambios.